Tomografía computada de tórax
Hallazgos: Examen limitado por artefacto de movimiento. Árbol tráqueo-bronquial principal de calibre normal y permeable. Pulmones hipoinsuflados, sin condensación, con opacidades parenquimatosas bibasales hipoventilatorias. Nódulo de 3 mm en el segmento anterior del lóbulo superior y segmento lateral del lóbulo medio derecho, de naturaleza indeterminada. No hay derrame pleural. Pequeño neumotórax en el aspecto anterior del hemitorax izquierdo. Aorta toráxica, troncos arteriales supra aórticos y arteria pulmonar de calibre normales y permeables. Corazón de tamaño normal, sin derrame pericardico. No se observa linfonodos mediastínicos mayores a 10 mm. Leve neumoperitoneo.
Impresión: Neumotórax izquierdo. Nódulos del segmento anterior del LSD y del segmento lateral del LMD, de naturaleza indeterminada. Leve neumoperitoneo.